TC de tórax
Hallazgos: Árbol traqueo-bronquial principal permeable. Pulmones adecuadamente insuflados, sin imágenes de condensación ni nódulos. Opacidad focal en vidrio esmerilado de aproximadamente 14 mm de diámetro, con pequeño componente sólido central de 4 mm aproximadamente en LSD . No ha mostrado cambios significativos. Cercano a este nódulo se observa un engrosamiento solido periférico con un componente nodular de aproximadamente 1 cm y calcificaciones periféricas. Enfisema centro-lobulillar y paraseptal. Significativa disminución de las opacidades reticulares, nodulares mal delimitadas y en vidrio esmerilado de predominio peribroncovascular en los lóbulos inferiores y en lóbulo medio. Superficies pleurales y pericardio sin alteraciones. Corazón de tamaño normal. Grandes vasos mediastínicos de trayecto y calibre normales. El tronco de la arteria pulmonar mide 24mm. Aumento de tamaño y confluencia de adenopatías paratraqueales inferiores derechas. Uno paratraqueal inferior derecho que media 10 mm actualmente mide 21 mm . Otro inferior al cayado de la ácigos que medía 21 mm, actualmente mide 36 mm. midiendo actualmente hasta 39mm. No han aparecido otras adenopatías hiliares ni mediastínicas. Esqueleto torácico sin lesiones.
Impresión: Control EPD con disminución de tamaño de opacidades bilaterales de las bases. Aumento de tamaño de las adenopatías mediastinicas e hiliares derechas. Nodulo subsolado mixto persistente del LSD, sospechoso de malignidad. Engrosamiento periférico con componente nodular en LSD de naturaleza indeterminada.